INFORME DE TC DE TÓRAX

DESCRIPCIÓN DE HALLAZGOS:
Se obtiene contraste adecuado de la arteria pulmonar y sus ramas. El tronco de la arteria pulmonar mide 2,6 cm de diámetro. No identifico defectos de llene sugerentes de trombos. Relación VD - VI menor a 1. Aorta permeable. A nivel de la aorta ascendente mide 3,5 cm. Ateromatosis cálcica aórtica. No observo linfonodos mediastínicos aumentados de tamaño. Árbol tráqueo-bronquial principal permeable. Leve derrame pleural bilateral. Áreas de aumento de la densidad en vidrio esmerilado bilaterales, asociado a aumento de grosor del intersticio axial ¿congestión pulmonar?. En el segmento anterior del lobulo superior izquiedo se observa una zona de mayor densidad asociada a bronquiectasias por tracción, lo que sugiere fibrosis.

IMPRESIÓN:
Examen negativo para trombolismo pulmonar. Ateromatosis cálcica aórtica.